TOMOGRAFÍA COMPUTADA DE TÓRAX
HALLAZGOS: Tráquea, vía aérea central permeable. Leve enfisema pulmonar de distribución preferente paraseptal y de predominio en lóbulos superiores. Bronquiectasias cilíndricas en ambos lóbulos inferiores, lóbulo medio y lingular. Alteración pulmonar difusa, con patrón predominante de aumento de la densidad del parénquima en vidrio esmerilado, asociado a la presencia de algunos quistes, fino patrón reticular intralobulillar, de predominio periférico. Nódulo de 6 mm basal lateral del lóbulo inferior derecho. Nódulo de 4 mm subpleural basal posterior del lóbulo inferior izquierdo. Aorta torácica de calibre normal, con acentuada calcificación. Se observa un trayecto venoso anómalo a través del reborde mediastínico superior izquierdo, que parece corresponder a una vena pulmonar de la língula, drenando hacia el tronco venoso izquierdo. Corazón de tamaño normal. No hay alteraciones pericárdicas. La arteria pulmonar se encuentra aumentada de calibre, alcanzando 30 mm. Hernia hiatal , por deslizamiento, de 8 cm. No hay derrame ni otras alteraciones de las superficies pleurales. Hemangioma vertebral de T9.
IMPRESIÓN DIAGNÓSTICA: Enfermedad pulmonar difusa con elementos de fibrosis, cuyo patrón es sugerente de neumonia por hipersensibilidad en etapa crónica de evolución. Sospecha de drenaje venoso anómalo parcial de la língula hacia tronco venoso izquierdo, se podría corroborar con Angiotac. Signos de hipertensión pulmonar. Hernia hiatal. Ateromatosis aórtica.